Informe de TC de tórax
Descripción de hallazgos: Árbol traqueo-bronquial principal permeable. Pulmones hipoinsuflados, opacidad de esmerilado peribroncovasculares en segmento medial y lateral del lóbulo medio y segmento inferior de la língula asociado a algunas imágenes de árbol en brote en el lóbulo medio. Vidrio esmerilado y retículo periférico en la base pulmonar derecha. No se observan nódulos pulmonares mayores 5 mm de diámetro. Se identifica derrame pleural. Pericardio sin alteraciones. Corazón impresiona levemente aumentada tamaño. Grandes vasos mediastínicos de trayecto y calibre normales. Tronco de la arteria pulmonar de 25 mm de diámetro. Ateromatosis mixta aórtico-coronaria. No se observan linfonodos mediastínicos aumentados de tamaño. Esqueleto torácico sin lesiones traumáticas ni destructivas evidentes.
Impresión: Hallazgos imagenologicos inespecificos para neumonía CoVID-19. Ateromatosis aórtico coronario. Leve cardiomegalia.